Hallazgos: Artefacto de movimiento respiratorio en las bases. Pulmones hipoinsuflados. Tráquea y bronquios fuentes permeables. Significativa disminución de tamaño y densidad de los focos de condensación descritos en estudio previo, persistiendo áreas en vidrio esmerilado y bandas parenquimatosas en lóbulos superiores e inferiores. Engrosamiento septal liso difuso, de predominio apical bilateral. Disminución del derrame pleural derecho, actualmente leve. Leve aumento del derrame pleurallaminar izquierdo Atelectasia pasiva de los segmentos posteriores del lóbulo inferior derecho. Corazón aumentado de tamaño. No se observa derrame pericárdico. Tronco de la arteria pulmonar mide 37 mm. Grandes vasos mediastínicos permeables. Ateromatosis calcificada en ahora, vasos supraaórticos y coronarios. No se observan linfonodos mediastínicos mayores de 10 mm. Esqueleto torácico sin lesiones traumáticas ni destructivas. Espondilosis multisegmentaria.
Impresión: Disminución de tamaño y densidad de los focos de condensación descritos en estudio previo. Engrosamiento septal liso que puede traducir edema pulmonar. Derrame pleural bilateral leve, mayor a derecha. Dilatación del tronco de la arteria pulmonar. Resto del estudio sin variación.